TC de tórax

Descripción de hallazgos:
Árbol tráqueo-bronquial principal permeable. Calcificaciones parietales de la traquea y bronquios principales. Grandes vasos mediastínicos de trayecto y calibre normal. Tronco de arteria pulmonar de calibre normal, mide 25 mm. Persiste banda atelectásica que compromete en forma completa el lóbulo medio, de aspecto cicatricial. Enfisema centrolobulillar bilateral, de distribución difusa, sin aumento significativo respecto a examen previo. No se observan imágenes de condensación. Nódulo sólido de 5 mm en el segmento posterior del LSD, de naturaleza indeterminada. Nódulo sólido de 3 mm en el segmento anterior del LSI. Nódulo calcificado de 2 mm en el segmento basal lateral, del LII. No se observa derrame pleural. No se observa linfonodos mediastínicos aumentados de tamaño. Corazón de tamaño normal. No se observa derrame pericárdico.

Impresión diagnóstica:
Enfisema pulmonar, sin cambios significativos respecto a examen previo. Atelectasia cicatricial del lóbulo medio. Pequeño nódulo sólido pulmonar de 5 mm en el LSD de naturaleza indeterminada.